Tomografía computada de tórax

Hallazgos:
Árbol traqueo-bronquial principal permeable. Escasas secreciones en el lumen traqueal. Pulmones sin imágenes de condensación. Estabilidad en los nódulos en vidrio esmerilado en el segmento apicoposterior del lóbulo superior izquierdo de 4 y 6 mm (imagen 62 y 60) y del segmento superior del lóbulo inferior izquierdo de 7 mm (imagen 109). Pequeños nódulos sólidos pulmonares bilaterales de hasta 4 mm, sin cambios significativos. Tenue vidrio esmerilado subpleural en los lóbulos inferiores, algo mayor a derecha, inespecífico, de leve menor cuantía. Superficies pleurales y pericardio sin alteraciones. Corazón de tamaño normal. Placas ateromatosas calcificadas que no determinan estenosis significativa de la aorta torácica en todos sus segmentos y en el origen de los vasos supraaórticos. No se observa linfonodos mediastínicos aumentados de tamaño. Esqueleto torácico sin lesiones traumáticas ni infiltrativas evidentes. Bocio sin cambios. Pequeña hernia hiatal por deslizamiento, sin cambios. Quistes parapiélicos renales izquierdos.

Impresión:
Pequeños nódulos pulmonares sólidos y subsólidos sin cambios. Ateromatosis cálcica aortica y de los vasos supraaórticos. Bocio. Hernia hiatal por deslizamiento.